HALLAZGOS: Vía aérea central permeable. Moderado enfisema pulmonar paraseptal y centrolobulillar homogénea asociado a fibrosis cortical de predominio basal. Opacidad nodular en el vértice pulmonar izquierdo, que permanecen de similar tamaño y densidad compara con estudio previo. No observo nuevos nódulos pulmonares. Las superficies de la pleura y el pericardio no muestran alteraciones. Grandes vasos mediastínicos de calibre normal, calcificación severa de aorta y coronarias. Corazón de tamaño normal. En imagen de abdomen superior se observan calcificaciones pancreáticas.
IMPRESIÓN DIAGNÓSTICA: Opacidad nodular del vértice izquierdo, que ha permanecido estable se sugiere mantener en control. Enfisema asociado a bronquiolitis respiratoria con fibrosis, sin cambios significativos. Ateromatosis aortocoronaria. Signos de pancreatitis crónica.